Hallazgos:
Árbol traqueo-bronquial principal permeable. Pulmones sin imágenes de condensación. Nódulo sólido de 5 mm en el segmento lateral del lóbulo medio (Imagen 158), sin cambios. No han aparecido nuevos nódulos. Opacidad nodular de 3 mm paracisural derecho, sin cambios. Atelectasias subsegmentarias bibasales. Superficies pleurales y pericardio sin alteraciones. Corazón de tamaño normal. Grandes vasos mediastínicos de trayecto y calibre normales. Ateromatosis cálcica de la aorta. No se observan linfonodos mediastínicos aumentados de tamaño. Esqueleto torácico sin lesiones traumáticas ni destructivas. Reservorio en pared torácica anterior izquierda con catéter con extremo en vena cava superior.

Impresión diagnóstica:
Nódulo pulmonar derecho de aspecto indeterminado, estable en tamaño.